Descripción de hallazgos:
Vía aérea principal permeable. Moderado derrame pleural derecho con densidad de agua, sin signos de loculación. Atelectasias segmentarias y subsegmentarias de los lóbulos inferiores y segmentaria medial del lóbulo medio. Dos nódulos en vidrio esmerilado de 9 y 7 mm del segmento apicoposterior del lóbulo superior izquierdo (imágenes 96 y 85, respectivamente). No se observan focos de condensación. Corazón de tamaño normal. Calcificación del plano valvular aórtico y de la aorta. No se observa derrame pericárdico. Calcificaciones coronarias. Grandes vasos mediastínicos de calibre normal. No se observan linfonodos aumentados de tamaño. Esqueleto torácico sin lesiones traumáticas ni destructivas. Cambios degenerativos en columna dorsal. Nódulo sólido mamario derecho de 12 mm y calcificación densa pequeña en la misma mama.

Impresión:
Moderado derrame pleural derecho. Atelectasias en lóbulos inferiores y del lóbulo medio. Nódulos pulmonares en vidrio esmerilado del lóbulo superior izquierdo, de naturaleza indeterminada. Se sugiere controlar en tres a seis meses. Ateromatosis aórtica coronaria. Nódulo mamario derecho.